Hallazgos: Retención de medio de contraste baritado a nivel del estómago, lo cual dificulta la visualización de los lóbulos inferiores. Árbol tráqueo bronquial principal permeable. Grandes vasos mediastínico de calibre y trayecto normal. Pulmones adecuadamente insuflados. Sin imágenes de condensación. Se observan tres nódulos en relación a la cisura derecha el mayor de ellos de 4 mm. No se observa derrame pleural. Leve neumotórax derecho. No se observan linfonodos mediastínicos aumentados de tamaño. En relación al tercio medio del esófago en su cara posterior se observa retención de contraste baritado que impresiona sobrepasar la pared esofágica que podría corresponder al sitio de perforación. No se observan neumomediastino ni signos de mediastinitis . Corazón de tamaño normal. No se observa derrame pleural. Nódulo del lóbulo tiroideo izquierdo de 12 mm de diámetro.
Impresión: Leve neumotórax derecho. No se observan signos categóricos de mediastinitis ni neumomediastino.